HALLAZGOS:
Tráquea y bronquios fuentes permeables. Múltiples nódulos y masas pulmonares bilaterales, con invasión de las paredes bronquiales, la de mayor tamaño en el lóbulo superior derecho, que impresiona de leve mayor tamaño que en estudio previo (actualmente mide 43 mm, previo 38 mm). Han aumentado de tamaño las condensaciones y masas peribroncovasculares centrales en el pulmón derecho, así como las imágenes nodulares periféricas de dicho pulmón y de lóbulo superior izquierdo. Enfisema pulmonar paraseptal y centrolobulillar bilateral. Opacidades reticulares y en vidrio esmerilado de predominio periférico, asociadas a algunas bronquiolectasias por tracción persisten sin variaciones significativas. Engrosamiento del intersticio axial y septal nodular en el pulmón derecho, especialmente en lóbulo superior y lóbulo medio. El derrame pleural izquierdo prácticamente ha desaparecido. Derrame pleural derecho aumentado de cuantía con algunos contornos convexos. Mínimo neumotórax derecho. Corazón de tamaño conservado. Leve derrame pericárdico. Numerosos linfonodos supraclaviculares, axilares, mediastínicos e hiliares bilaterales aumentados de tamaño, algunos dispuestos en conglomerados, de centro hipodenso de aspecto necrótico, sin cambios significativos. Tubo pleural derecho con extremo en la región póstero-medial e inferior del espacio pleural. Sonda enteral con extremo infradiafragmático. Hay disminución de calibre de las venas braquiocefálicas y vena cava superior por los linfonodos adyacentes, las que se encuentran permeables. Las lesiones líticas y escleróticas del esqueleto torácico previamente descritas no muestran variaciones. Fractura del décimo arco costal posterior derecho de aspecto antiguo. Leve cantidad de líquido peritoneal perihepático. Engrosamiento parietal y leve cantidad de líquido perivesicular. Adenopatías retroperitoneales.

IMPRESIÓN:
Neoplasia pulmonar diseminada, con aumento de tamaño de los focos de condensación y masas pulmonares derechas y del lóbulo superior izquierdo, que impresiona en relación con progresión de la enfermedad. Signos de linfangitis carcinomatosa a derecha. Derrame pleural derecho con signos de loculación y derrame pleural laminar izquierdo. Mínimo neumotórax derecho. Leve derrame pericárdico. Enfisema pulmonar y signos de enfermedad pulmonar intersticial con fibrosis, sin cambios. Adenopatías supraclaviculares, axilares y mediastínicas bilaterales, sin cambios.